TC de tórax
Descripción de hallazgos: Árbol tráqueo-bronquial principal permeable. Pulmones adecuadamente insuflados. Superficies pleurales y pericardio sin alteraciones. Corazón de tamaño conservado. Grandes vasos del mediastino de calibre y trayecto normal, sin demostrar engrosamiento parietal de los vasos evaluados. No se observa defectos de llene en el árbol arterial pulmonar. No se observa linfonodos mediastínicos aumentados de tamaño. Esqueleto torácico sin lesiones traumáticas ni infiltrativas evidentes.
Impresión: Examen sin hallazgos de significado patológico actual.